Informe de TC de tórax

Descripción de hallazgos:
Vía aérea principal. No se observa imágenes de condensación. Pequeñas imágenes lineales de aspecto residual en el ápice del pulmón derecho. Pequeño nódulo de 2 mm. en el segmento basal anterior del lóbulo inferior derecho. Grandes vasos mediastínicos de trayecto y calibre conservados. Cámaras cardíacas de tamaño normal. No se observa linfonodos mayores de 10 mm. en el mediastino. Esófago distendido, con contenido líquido-gaseoso asociado a cambios postquirúrgicos a nivel distal. Reservorio de quimioterapia derecho con catéter subclavio derecho con extremo en vena cava superior.

Impresión:
Pequeño nódulo pulmonar derecho. Resto del estudio sin hallazgos significativos.